Tomografía computada de tórax
Descripción de hallazgos: Examen técnicamente adecuado, con buena opacificación de la arteria pulmonar y sus ramas. No se observan defectos de llene en el árbol arterial pulmonar compatibles con trombos. Tronco de la arteria pulmonar de 30 mm de diámetro. Cámaras cardiacas de tamaño conservado, con relación VD/VI < 1. Grandes vasos mediastínicos de trayecto y calibre normales. Adenopatías paraaórticas, paratraqueales inferiores ysubcarinales, de hasta 12 mm. Superficies pleurales y pericardio sin alteraciones. Árbol traqueo-bronquial principal permeable. Pulmones disminuidos de volumen. Extensas opacidades pulmonares, predomina la consolidación, con escaso componente de vidrio esmerilado, las alteraciones se distribuyen en regiones peribroncovasculares y periféricas, presentando retracción broncovascular y adoptan patrón peri lobulillar hacia las bases, signos de organización. Esqueleto torácico sin lesiones traumáticas ni infiltrativas evidentes. Disminución difusa de la densidad hepática, compatible con esteatosis.
Impresión: Examen sin evidencias de tromboembolismo pulmonar. Extensa neumonía multifocal con elementos de organización, patrón típico para COVID-19. Adenopatías mediastínicas. Esteatosis hepática.